INFORME DE TC DE TÓRAX

HALLAZGOS:
Se logra adecuado contraste a nivel de arteria pulmonar y ramas segmentarias. No se observan defectos de llene sugerentes de trombos. Arteria pulmonar y ramas principales dilatadas. Mide 30 mm en el tronco. Restantes vasos mediastínicos de trayecto y calibre normales. Calcificaciones parietales aórticas, coronarias y en valvula aórtica y mitral. Cámaras cardiacas izquierdas dilatadas, predominantemente la aurícula. No hay desviación de septo interventricular y la relación VD/VI es menor a 1. Atelectasia cicatricial del lóbulo superior derecho, con bronquiectasias quísticas y varicosas con calcificaciones en su espesor. Densidades reticulares apicales izquierdas de aspecto cicatricial. Bandas atelectásicas en lóbulos inferiores. Densidad irregular de 14 mm en el LSD, de naturaleza indeterminada. No se observan focos de condensación. No se observa derrame pleural. Linfonodos mediastínicos levemente aumentados de tamaño, algunos de ellos calcificados. Hernia hiatal. Severa escoliosis dorsal.

IMPRESIÓN:
Examen sin evidencia de tromboembolismo pulmonar. Signos de hipertensión pulmonar. Dilatación de las cámaras cardiacas izquierdas. Atelectasia cicatricial del lóbulo superior derecho, con bronquiectasias. Ateromatosis cálcica aorto-coronaria. Hernia hiatal.